TOMOGRAFÍA COMPUTADA DE TÓRAX
DESCRIPCIÓN DE HALLAZGOS: Árbol traqueo-bronquial principal permeable. Pulmones adecuadamente insuflados, sin imágenes de condensación ni nódulos sospechosos. Superficies pleurales y pericardio sin alteraciones. Corazón de tamaño normal. Ateromatosis cálcica coronaria. Grandes vasos mediastínicos de trayecto y calibre normales. Ateromatosis cálcica aórtica. No se observa linfonodos mediastínicos aumentados de tamaño. Leve espondilosis dorsal. No se identifica lesiones óseas destructivas. Tiroides presenta crecimiento de tamaño difuso, con algunos nódulos y calcificaciones en su interior, determina disminución de calibre de la tráquea superior y el lóbulo izquierdo se extiende al mediastino superior.
IMPRESIÓN: Bocio nodular. Ateromatosis aórtica y coronaria.